DESCRIPCIÓN DE HALLAZGOS: Se logra adecuado contraste de arteria pulmonar sus ramas. Defecto de llene central a nivel del tronco de la arteria pulmonar derecha que se extiende hacia la arteria interlobar y ramas segmentarias basales. Se observa otro defecto de llene central a nivel de rama para el lóbulo superior derecho. El tronco de la arteria pulmonar mide 43 mm. La relación ventrículo derecho/ventrículo izquierdo es igual a 1. Condensación atelectásica bibasal asociado a moderado derrame pleural bilateral. Tubo traqueal con extremo distal a 5.6 cm. de la carina. No se observa neumotórax No se observan linfonodos mediastínicos aumentados de tamaño.
IMPRESIÓN: Tromboembolismo pulmonar agudo con signos de sobrecarga ventricular derecha. Derrame pleural bilateral moderado asociado a atelectasias pasivas de los segmentos dependientes.